TC de tórax
Hallazgos: Árbol traqueo bronquial principal permeable. Bronquiectasias cilíndricas y leve engrosamiento bronquial central. Enfisema centrolobulillar y paraseptal difuso moderado, sin cambios. Nódulos pulmonares sin cambios, ubicados en LSD, LM y LII (imágenes 76, 159, 219, 84). No se observan nuevos nódulos. No se observa focos de condensación. Pleura sin alteraciones. Corazón de tamaño normal. Pericardio sin alteraciones. Grandes vasos mediastínicos de trayecto y calibre normal. Ateromatosis cálcica aórtica y coronaria. No se observa adenopatías mediastínicas ni hiliares. Cambios degenerativos en columna dorsal asociado a esclerosis de las plataformas e incurvación escoliótica de convexidad derecha sin cambios. Reservorio quimioterapia en pared torácica izquierda con catéter con extremo distal en vena innominada.
Impresión: Nódulos pulmonares estables en el tiempo. Enfisema pulmonar moderado, sin cambios. Ateromatosis aorto-coronaria.